Informe de TC de tórax

Descripción de hallazgos:
Árbol traqueo-bronquial principal permeable. Foco mal definido de opacidad en vidrio esmerilado con algunas áreas de relleno alveolar y engrosamiento de los septos en el segmento apicoposterior de lóbulo superior izquierdo, adyacente a la cisura. Pequeños nódulos pulmonares de entre 3 y 5 mm en segmentos anterior del LSI (imagen 96), en língula inferior adyacente a un quiste aéreo (imagen 182), en segmento superior de lóbulo inferior derecho (imagen 81) y otros subpleurales en lóbulo inferior izquierdo (imágenes 212 y 240). Algunos de ellos de morfología poligonal podrían corresponder a linfonodos intrapulmonares. Nódulo calcificado de 2mm en segmento superior de lóbulo inferior izquierdo, benigno. Quistes pulmonares aéreos y de pared fina de hasta 13 mm en lóbulo inferior izquierdo y língula. Superficies pleurales y pericardio sin alteraciones. Corazón de tamaño normal. Grandes vasos mediastínicos de calibre conservado. No se observan adenopatías mediastínicas, hiliares ni axilares. Esqueleto torácico sin lesiones de aspecto agresivo. Leve aumento difuso del tamaño de la glándula tiroides..

Impresión:
Foco mal definido en vidrio esmerilado con algunas área de relleno alveolar en lóbulo superior izquierdo que podría tener un origen inflamatorio - Infeccioso. Se sugiere controlar su evolución. Pequeño nódulos pulmonares inespecíficos. Quistes pulmonares izquierdos.